Descripción de hallazgos: Árbol traqueo-bronquial principal permeable. Fenómenos de impactación mucosa de la vía aérea periférica en el lóbulo superior derecho. Discreta opacidad en vidrio esmerilado en base derecha, probablemente por hipoinsuflacion. No se identifica imágenes de condensación ni nódulos. Banda parenquimatosa de aspecto residual en el segmento superior del lóbulo inferior derecho. Superficies pleurales y pericardio sin alteraciones. Corazón de tamaño normal. Ateromatosis cálcica aortocoronaria Grandes vasos mediastínicos de trayecto y calibre normales. No se observa linfonodos mediastínicos aumentados de tamaño. Esqueleto torácico sin lesiones traumáticas ni infiltrativas evidentes.
Impresión: Ateromatosis cálcica aortocoronaria.